Informe de TC de tórax
Hallazgos: Se obtiene contraste adecuado de la arteria pulmonar y sus ramas, hasta nivel segmentario. Tronco de la arteria pulmonar de calibre normal. No se observa defectos de llene sugerentes de trombo. Cámaras cardiacas de tamaño normal. Relación VD/VI menor a 1. Pulmones adecuadamente insuflados. No se observan imágenes de condensación. Banda atelectasica del lobulo inferior derecho. Nódulo de 4 mm en el segmento superior del LID